Informe de TC de tórax

Hallazgos:
Tráquea y bronquios principales permeables. Cambios postquirúrgicos y elementos de sutura región apical del pulmón derecho. No se observan imágenes de condensación ni nódulos pulmonares sospechosos. No se identifica neumotórax ni derrame pleural. Superficies pleurales y pericardio sin alteraciones. Grandes vasos mediastínicos de calibre y trayecto conservados. Corazón de tamaño normal. No se identifican adenopatías mediastínicas. Esqueleto torácico sin lesiones infiltrativas ni destructivas evidentes.

Impresión:
Control de neumotórax tratado. Examen sin hallazgos patológicos.